Tomografía computada de tórax
Descripción de hallazgos: En el territorio vascular pulmonar no se observan defectos de llene que sugieran tromboembolismo. El tronco de la arteria pulmonar mide 27 mm, Corazón con aumentado de tamaño en las cavidades derechas. Adenopatías mediastínicas e hiliares sin variaciones. En el parénquima pulmonar persisten los focos de condensación visualizados en estudio previo, sin cambios. Ha aumentado el compromiso en vidrio esmerilado ya sea en extensión o en densidad al comparar con estudios anteriores. Tubo traqueal bien situado.
Impresión diagnóstica: Examen negativo para tromboembolismo pulmonar. Adenopatías hiliares y mediastínicas sin cambios. Aumento del compromiso pulmonar al comparar con estudio anterior.